Hallazgos:
Se ha retirado tubo de drenaje de la región axilar derecha. Significativo aumento de tamaño de prácticamente todas las lesiones sólidas que se controlan. En particular la lesión masiforme de la región pectoral - axilar derecha muestra realce heterogéneo y mide actualmente 79 x 42 y 128 mm en sus ejes axiales mayores y longitudinal respectivamente. Además, tanto en la región mamaria y en la pared torácica derecha, han aparecido otras numerosas lesiones nodulares irregulares y masiformes adyacentes, con una de mayor tamaño de 45 x 62mm. La lesión de mayor tamaño compromete distintos planos de la pared torácica, muestra signos de invasión de la musculatura intercostal con impronta la superficie pleural, contacta la superficie cortical del primeros arcos costales superiores donde se observa discreta irregularidad de la superficie cortical del segundo y tercer arco. Engrosamiento nodular e irregular de cicatrices quirúrgicas de la pared dorsal. Existen numerosas adenopatías adyacentes e importante engrosamiento de tractos en el espesor del celular subcutáneo de la extremidad superior derecha, así como del plano cutáneo. Vena subclavia derecha con signos sugerentes de trombosis crónica, sin cambios significativos. La arteria subclavia derecha presenta un trayecto en parte a través de la masa de mayor tamaño. Restantes grandes vasos mediastínicos sin alteraciones significativas. Corazón de tamaño normal. No se observa derrame pericárdico significativo. No se observan linfonodos mediastínicos aumentados de tamaño. Superficies pleurales y pericardio sin alteraciones. Árbol traqueo-bronquial principal permeable. Pulmones sin imágenes de condensación. Han aparecido al menos dos nódulos sólidos bien definidos, uno en el lóbulo superior izquierdo de 4 mm (imagen 109) y otro en el segmento basal posterior del lóbulo inferior izquierdo de 9 mm (imagen 206). Reservorio de quimioterapia infraclavicular derecho, con extremo distal en vena cava superior.

Impresión:
Aumento significativo de las masas de aspecto neoplásico axilar- pectoral y de la pared torácica a derecha, con signos sugerentes de invasión de la pared. Asocian cambios inflamatorios de la piel y tejido celular subcutáneo adyacente y numerosas adenopatías locales. Nódulo pulmonar basal izquierdo, con el aspecto de implante secundario.